DESCRIPCIÓN DE HALLAZGOS:
Árbol traqueo bronquial principal permeable. Ascenso del hemidiafragma derecho. Opacidades reticulares intralobulillares de predominio basal y periférico, asociado a la presencia de bronquiectasias y bronquioloectasias por tracción y tenue vidrio esmerilado, sin evidentes fenómenos de panalización. No se observan imágenes de condensación, ni nódulos de aspecto sospechoso. Corazón de tamaño normal. No se observa derrame pericárdico. Dilatación del tronco de la arteria pulmonar 32 mm. Restante de los grandes vasos mediastínicos de calibre y trayecto normales. Placas calcificadas parietales de aorta y de algunos de sus troncos supra aórticos. Linfonodos mediastínicos paraaórticos, paratraqueales derechos, subcarinales y paraesofagicos, este último de hasta 12 mm, algunos de ellos parcialmente calcificados. Pequeña hernia hiatal por deslizamiento. No se observa derrame pleural. Esqueleto torácico sin evidencias de lesión ósea destructiva. Cambios degenerativos multisegmentarios de la columna dorsal.

IMPRESIÓN:
Enfermedad pulmonar difusa fibrótica con patrón de posible UIP. Aumento de calibre de la arteria pulmonar. Pequeña hernia hiatal por deslizamiento. Ateromatosis aórtica y de los troncos supra aórticos.